TC DE TÓRAX

HALLAZGOS:
Se compara con tomografía computada previa de marzo del 2010 y enero del 2008. Se observa mayor compromiso pulmonar, con aparición de varias zonas parchadas de atenuación en vidrio esmerilado, particularmente lobulo superior derecho, lobulo medio y lóbulos inferiores. Algunas de estas son más confluentes y forman pequeños focos de condensación lobulillares. En anteriores zonas de atenuación en vidrio esmerilado han evolucionado a retículo intralobulillar, haciéndose más notorias las bronquiectasias por tracción. Han aparecido también varias densidades centrolobulillares. Imágenes de enfisema centro lobulillar en ambos pulmones sin variaciones, Nódulo pulmonar de 5 mm de bordes irregulares en el segmento ápico posterior del lóbulo superior izquierdo sin cambios respecto a tomografía computada previa. Algunos nódulos calcificados pulmonares en ambos lóbulos superiores. Linfonodos mediastínicos aumentados de tamaño, algunos calcificados en la región subcarinal, sin cambios. Se observan suturas esternales y válvula de reemplazo aórtico. Gruesas calcificaciones del septo interventricular. No se observa derrame pericárdico. No se observa derrame pleural. Clips quirúrgicos en el segmento basal anterior del lóbulo inferior derecho. Árbol tráqueo bronquial principal permeable.

IMPRESIÓN:
Enfermedad pulmonar difusa con signos sugerentes de actividad y evidencias de progresión hacia fibrosis en algunas zonas.